Hallazgos:
Examen técnicamente adecuado, con buena opacificación de la arteria pulmonar y sus ramas. No se observa defectos de llene en el árbol arterial pulmonar compatibles con trombos. Tronco de la arteria pulmonar de calibre normal, mide 25 mm de diámetro. Cámaras cardiacas de tamaño conservado, con relación VD/VI menor 1. Pericardio sin alteraciones. Restantes vasos mediastínicos sin alteraciones. Como variante anatómica la arteria carótida común izquierda nace desde la base del tronco braquiocefálico. No se observa linfonodos mediastínicos mayores de 10 mm de diámetro menor. Linfonodos calcificados mediastínicos e hiliares. Mínimo derrame pleural bilateral, algo mayor a izquierda. Pequeña calcificación pleural basal derecha, inespecífica. Árbol traqueo-bronquial principal permeable. Bronquiectasias cilíndricas bilaterales, de predominio en el segmento apical del LSD. Opacidad pulmonar parcialmente calcificada, de aspecto cicatricial en el ápice del LSD. Mínimo enfisema paraseptal en el lóbulo superior izquierdo. Leve engrosamiento septal de los lóbulos inferiores y algunas opacidades perihiliares en vidrio esmerilado. Atelectasias subsegmentarias basales izquierdas. Nódulo calcificado de 4 mm (imagen 89) en el segmento anterior del LSD, benigno. Múltiples fracturas costales bilaterales, varias con más de un foco de fractura, presentan reacción perióstica y leve aumento de volumen de las partes blandas adyacentes. La fractura del segundo arco costal anterior izquierdo se encuentra desplazada. Compromiso osteolítico del manubrio esternal asociado a moderado aumento de volumen y densidad de las partes blandas adyacentes, sin colecciones líquidas delimitadas. Catéter venoso central yugular con extremo distal en vena cava superior.

Impresión:
Examen sin evidencias de tromboembolismo pulmonar. Osteolisis del manubrio esternal asociado a cambios de aspecto inflamatorio de las partes blandas adyacentes, lo que puede ser de origen infeccioso o estar en contexto de enfermedad de base. Derrame pleural laminar bilateral. Signos de edema intersticial pulmonar. Múltiples fracturas costales bilaterales con signos de consolidación en evolución. Acuñamientos vertebrales dorsolumbares. Mínimo enfisema pulmonar.